Informe de TC de tórax

Hallazgos:
Árbol traqueo-bronquial principal permeable. No se observa focos de condensación ni signos de enfermedad intersticial. Pequeño nódulo calcificado en segmento posterior de lóbulo superior derecho, benigno. No se observa nódulos sospechosos.. No se observa derrame pleural. Corazón de tamaño normal. Leve engrosamiento pericárdico de hasta 5 mm de espesor, sin calcificaciones. Grandes vasos mediastínicos de trayecto y calibre conservado. Aorta con calcificaciones parietales. No se observa linfonodos mediastínicos aumentados de tamaño. Esqueleto torácico sin lesiones traumáticas ni infiltrativas. Algunas calcificaciones centrales de discos intervertebrales dorsales inferiores. Calcificación perihumeral derecha.

Impresión:
Leve engrosamiento pericárdico. Ateromatosis aórtica.